Informe de TC de tórax

Hallazgos:
Extenso defecto alargado compatible con trombo en la vena yugular interna, cava superior y auricula derecha. Se logra adecuado contraste a nivel de arteria pulmonar y ramas segmentarias. No se observan defectos de llene sugerentes de trombos. Arteria pulmonar a nivel de la bifurcación de calibre en límite normal superior. Cámaras cardiacas de tamaño normal, sin desviación de septo y con relación VD/VI menor a 1. Árbol tráqueo-bronquial principal permeable. Grandes vasos mediastínicos de trayecto y calibre normal. Múltiples focos de condensación bilaterales principalmente en LSI y segmentos basales de ambos lóbulos inferiores, la mayoria de centro hipodenso (necrotico) y algunos con cavitación central. Leve derrame pleural bilateral. No se observa linfonodos mediastínicos aumentados de tamaño. Adenopatías axilares bilaterales de hasta 14 mm.

Impresión diagnóstica:
Gran trombo alargado de la VCS y auricula derecha. Examen negativo para tromboembolismo pulmonar. Focos de condensación de centro necrótico bilaterales, algunos cavitados, compatible con embolía séptica. Adenopatías axilares